TC de tórax
Hallazgos: Árbol traqueobronquial principal permeable. Algunas impactaciones mucosas en bronquios subsegmentarios bilaterales, que comprometen todos los lóbulos y se asocian a algunas dilataciones bronquiales, particularmente en el lóbulo medio y língula y nodulillos centrolobulillares. Resolución de los focos de condensación bilaterales. Lesión nodular endobronquiolar en el segmento apical del LSD (imagen 43) de similar tamaño, mide 11 mm. Nódulos pulmonares sólidos de 4 mm (imagen 255) y otro subpleural de 7 mm (imagen 228) en el segmento basal posterior del LID, que no estaban en TC de abril de 2019 previo a neumonia. Enfisema centrolobulillar y paraseptal sin cambios. Engrosamiento pleuroparenquimatoso apical bilateral, mayor a derecha, sin cambios. Se ha resuelto el derrame pleural bilateral. Aneurisma sacular del cayado aórtico de 8 mm, sin cambios. Tronco de arteria pulmonar de calibre normal. Placas de ateroma cálcica y no cálcica de vasos supraaórticos y aorta. Trombosis crónica de la vena yugular interna derecha. Corazón de tamaño normal, sin derrame pericárdico. No se observa linfonodos mediastínicos que mida más 10 mm. Trayecto cervical anterior fino de contenido líquido post traqueostomía. Tiroides levemente aumentada de tamaño, con nódulos hipodensos. Esófago engrosado de forma difusa, de aspecto edematoso. Anastomosis esófago- enteral supradiafragmática. No han aparecido lesiones óseas de aspecto agresivo. Reservorio de quimioterapia en hemitórax derecho con extremo distal en vena cava superior. Catéter venoso central izquierdo de inserción periférica con extremo distal en vena cava superior.
Impresión: Resolución focos de condensación bilaterales. Aparición de nódulos pulmonares sólidos derechos, de naturaleza indeterminada. Resto del estudio sin variaciones significativas.